Tomografía computada de tórax
Descripción de hallazgos: Vía aérea principal permeable. Leve engrosamiento de las paredes bronquiales bilateral, mayor a izquierda. Ascenso del hemidiafragma izquierdo. No se observa focos de condensación. Nódulo pulmonar sólido de márgenes especulados, ubicado en el segmento superior del lóbulo inferior derecho, que mide aproximadamente 25 mm y que en estudio seriado tras la administración de medio de contraste realza más de 15 UH. Pequeño nódulo pulmonar subpleural de 4 mm en el segmento superior del lóbulo inferior izquierdo. Opacidades reticulares y micronodulares pulmonares bilaterales, de predominio periférico. No se observa derrame pleural. Placas pleurales calcificadas bilaterales, con compromiso de la pleura diafragmática. Tronco de la arteria pulmonar de calibre normal. Aorta ascendente aumentada de calibre hasta 40 mm. Placas de ateroma calcificadas parietales aórticas y en troncos supraaórticos. Corazón de tamaño conservado. Extensas calcificaciones en arterias coronarias y calcificaciones en plano valvular mitral. Linfonodos mediastínicos de tamaño conservado. Pequeña hernia hiatal por deslizamiento. Hernia diafragmática posterior derecha con contenido adiposo. Nódulo sólido suprarrenal izquierdo de 27 mm. Hernia de la línea media supraumbilical con contenido adiposo.
Impresión: Nódulo pulmonar izquierdo sospechoso de malignidad. Hallazgos compatibles con enfermedad pleuropulmonar relacionada a asbesto. Pequeño nódulo subpleural izquierdo de naturaleza indeterminada. Extensa ateromatosis cálcica aórtica, de troncos supraaórticos y de arterias coronarias. Nódulo sólido suprarrenal izquierdo.